TOMOGRAFÍA COMPUTADA DE TÓRAX
DESCRIPCIÓN DE HALLAZGOS: Tráquea y bronquios principales permeables. No se identifica focos de condensación. Atelectasias subsegmentarias bibasales, mayores a derecha. Leve regresión y disminución de tamaño de áreas en vidrio esmerilado del LSI. Engrosamiento liso de los septos interlobulillares del parénquima pulmonar circundante al hilio pulmonar izquierdo y del LID, asociado a vidrio esmerilado a izquierda y algunos nódulos centrolobulillares a derecha. Nódulo espiculado de 11 mm de diámetro (imagen 51), no presente en el estudio previo. Leve aumento de tamaño del nódulo del segmento lateral del LM (imagen 189), mide 10 mm versus 8 mm en estudio previo. Los restantes nódulos pulmonares no muestran variaciones. Zonas de fibrosis y bronquiolectasias por tracción del LID sin variaciones. Algunas imágenes de enfisema centrolobulillar en los segmentos lateral de la língula y apical del LSD . Leve derrame pleural bilateral, mayor a izquierda. Linfonodos paratraqueal superior derecho de 11 mm e hiliares bilaterales de hasta 10 mm de diámetro sin variaciones significativas respecto a estudio previo. Corazón de tamaño normal. Leve derrame pericárdico. Grandes vasos mediastínicos de trayecto habitual. Placas de ateroma calcificadas del arco aórtico y arterias coronarias. No se observa lesiones óseas destructivas.
IMPRESIÓN: Aumento de compromiso intersticial pulmonar bilateral, especialmente a derecha. Nódulos pulmonares bilaterales de naturaleza indeterminada, algunos de ellos de mayor tamaño, pueden corresponder a focos inflamatorios. Se sugiere controlar. Leve derrame pleural bilateral y leve derrame pericárdico. Adenopatías hiliares y mediastínicas sin variaciones. Resto sin cambios significativos.